TC de tórax

Hallazgos:
Árbol traqueo-bronquial principal permeable. No se observa focos de condensación ni nódulos pulmonares de aspecto sospechoso. Tenues opacidades en vidrio esmerilado peribroncovasculares en el lóbulo inferior derecho. Leve enfisema pulmonar centrolobulillar. Pleura y pericardio sin alteraciones. Grandes vasos mediastínicos de calibre normal. Ateromatosis aórtica y de vasos supraaórticos, con compromiso de la arteria subclavia izquierda proximal de aproximadamente 50% de calibre del lumen. Corazón de tamaño normal. No se identifican linfonodos mediastínicos aumentados de tamaño. No se observa lesiones óseas de aspecto agresivo. Cambios degenerativos de columna dorsal. Pequeños nódulos hipodensos tiroideos bilaterales.

Impresión:
Estudio sin evidencia de diseminación torácica de primario conocido. Tenue vidrio esmerilado en el lóbulo inferior derecho, pudiera ser de origen inflamatorio. Ateromatosis aórtica y de vasos supraaórticos. Enfisema pulmonar. Nódulos tiroideos.